Hallazgos: Árbol tráqueo-bronquial principal permeable con tubo endotraqueal bien situado. Sonda enteral con extremo en esófago distal, el que se observa dilatado en algunos segmentos, engrosado y con realce parietal y aumento de la atenuación del tejido adiposo adyacente. Atelectasias y condensación de ambos lobulos inferiores. Condensación del segmento posterior del lobulo superior derecho. Derrame pleural bilateral de leve cuantía. No se observa linfonodos mediastínicos aumentados de tamaño. Grandes vasos mediastínicos de trayecto y calibre normal. No se identifican signos de trombosis hasta las ramas subsegmentarias visibles. Corazón de tamaño normal.
Impresión diagnóstica: Condensación con componente atelectásico de ambos lobulos inferiores, posiblemente por aspiracion. Leve derrame pleural bilateral Hallazgos descritos a nivel esofágico que pueden corresponder a cambios inflamatorios.